Hallazgos: Examen técnicamente adecuado, con buena opacificación de la arteria pulmonar y sus ramas. No se observan defectos de llene en el árbol arterial pulmonar compatibles con trombos. Tronco de la arteria pulmonar de 24 mm de diámetro. Relación VD/VI < 1. Grandes vasos mediastínicos sin alteraciones. No se observan linfonodos mediastínicos aumentados de tamaño. Corazón aumentado de tamaño y reflujo de medio de contraste hacia las venas hepáticas. Superficies pleurales y pericardio sin alteraciones. Árbol traqueo-bronquial principal permeable. Pulmones adecuadamente insuflados, sin imágenes de condensación ni nódulos. Fina banda atelectasica subsegmentara a nivel de lóbulo medio. Cambios degenerativos de la columna dorsal. Suturas metálicas de esternotomía bien posicionadas. Escasa cantidad de líquido libre perihepático y periesplénico. Imagen quística renal derecha.
Impresión: Examen sin evidencias de tromboembolismo pulmonar. Fina banda atelectasica en lobulo medio. Cardiomegalia. Leve cantidad de líquido libre intrabdominal.